Informe de TC de tórax

Hallazgos:
Árbol tráqueo-bronquial principal permeable. Opacidades reticulares y bronquielectasias y bronquiectasias por tracción, asociado a presencia de áreas de panalización difusas, de predominio basal y periférico. Pequeños nódulos pulmonares bilaterales, algunos de ellos calcificados, todos menores a 3 mm, inespecíficos. No se observa nódulos sospechosos. No se observa focos de condensación. No se observa derrame pleural ni neumotórax. Silueta cardíaca de tamaño normal. No se observa derrame pericárdico. Grandes vasos mediastínicos de trayecto y calibre normales. Ateromatosis calcificada aorto-coronaria y en el origen de los vasos supraaórticos. Adenopatías cervical inferior izquierda, paratraquelas superiores e inferiores bilaterales, paraaórticas, prevascular, hiliares derechas y subcarinales de hasta 15 mm. Cambios degenerativos de la columna dorso lumbar y de las articulaciones esterno-claviculares. En los segmentos evaluados del abdomen no se visualiza el riñón izquierdo.

Impresión:
Signos de enfermedad pulmonar intersticial difusa, compatible con UIP. Adenopatías mediastínicas e hiliares derecha. Ateromatosis aortocoronaria y de vasos supraaórticos.